TC de tórax
Hallazgos: Traquea y bronquios principales permeables y de calibre normal. No se observan focos de condensación ni nódulos pulmonares. No se observa derrame pleural. Grandes vasos de configuración y calibre conservado. Corazón de tamaño normal. No se observan linfonodos hiliares o mediastínicos aumentados de tamaño.
Impresión: Examen sin hallazgos significativos.